TC DE TÓRAX

HALLAZGOS:
Estudio con artefacto de movimiento en las bases. Tráquea y bronquios fuentes permeables. Se identifica tenues opacidades en vidrio esmerilado de predominio periférico ubicada en todos los lóbulos pulmonares. No observo derrame pleural ni neumotórax. No observo linfonodos mediastínicos mayores de 10 mm. Corazón de tamaño normal, sin derrame pericárdico. Grandes vasos mediastínicos permeables. Ateromatosis aortocoronaria Esqueleto torácico sin aparición de lesiones de aspecto agresivo. Ginecomastia bilateral, sin cambios. Catéter venoso central yugular derecha con extremo distal insinuado vena cava inferior. Hernia hiatal sin cambios.

IMPRESIÓN:
Hallazgos descritos en parénquima pulmonar de probable origen inflamatorio infeccioso, podría estar en contexto de neumonía viral.